TC de tórax

Hallazgos:
Árbol traqueo-bronquial principal permeable. No observo imágenes de condensación. Nódulos sólidos bien definidos, el mayor de ellos de 11 mm en segmento medial del lóbulo medio, otro en el mismo segmento de 4 mm, en el segmento basal posterior del LID de 6 mm. A izquierda se observa al menos otros 4 nódulos, el mayor de ellos de 4 mm. Los nódulos derechos de mayor tamaño son de ubicación endovascular. Superficies pleurales y pericardio sin alteraciones. Corazón de tamaño normal. Grandes vasos mediastínicos de trayecto y calibre normales. No se observa linfonodos mediastínicos aumentados de tamaño. Esqueleto torácico sin lesiones de aspecto agresivo. Hallazgos: Nódulos pulmonares bilaterales sugerentes de implantes secundarios de primario conocido.